Tomografía computada de tórax
Hallazgos: Se observan electrodos epicárdicos. Se evidencia marcapaso en región pectoral izquierda, con tres electrodos, uno en orejuela derecha, en ventrículo derecho y en seno venoso coronario. Suturas metálicas de esternotomía. Sonda enteral con extremo distal en estómago. Árbol traqueo bronquial principal permeable, con ocupación parcial de la porción declive del lumen, compatible con secreciones Condensación atelectásica del lóbulo inferior izquierdo y segmentaria del lóbulo inferior derecho, asociado a moderado derrame pleural bilateral, mayor a izquierda. Grandes vasos mediastínicos de calibre y trayecto conservado, con placas de ateroma calcificados a nivel de ambas arterias subclavia y aorta. Calcificaciones en arterias coronarias y anillo valvular aórtico. Impresiona existir aumento de tamaño del corazón. Se observan pequeñas placas pleurales parietales calcificadas a nivel paraespinal, en forma bilateral.
Impresión diagnóstica: Moderado derrame pleural bilateral, mayor a izquierda, asociado a atelectasias pulmonares. Ateromatosis cálcica aórtica y subclavias bilaterales. Ateromatosis cálcica de arterias coronarias. Calcificación de anillo valvular aórtico. Aumento de tamaño cardíaco.